TC DE TÓRAX
HALLAZGOS: Arbol tráqueo bronquial principal permeable. Foco de condensación y aumento de atenuación en vidrio esmerilado en lóbulo inferior izquierdo que compromete el segmento superior y posterior del LID. Nódulos pulmonares bilaterales, la mayoría calcificados sin cambios. Enfisema centro lobulillar y paraseptal bilateral mayor a lóbulos superiores. Engrosamiento pleural focal en segmento basal posterior lóbulo inferior derecho, sin cambios. Leve derrame pleural izquierdo, no presente en estudio anterior. Corazón aumentado de tamaño. Calcificaciones en válvula mitral y aórtica Grandes vasos mediastínicos de trayecto y calibre conservado. Aorta ascendente mide 39 mm., descendente 29 y tronco de la arteria pulmonar 32 mm. Calcificaciones parietales aórticas y de arterias coronarias. Linfonodos mediastínicos aumentados de tamaño, el mayor subcarinal de 16 mm, sin variaciones. Esqueleto óseo sin lesiones destructivas. Hipoplasia de cuarto arco costal derecho. Riñón presenta imágenes espontáneamente densas periférica
IMPRESIÓN: Foco de condensación en lóbulo inferior izquierdo compatible con neumonia. Leve derrame pleural izquierdo. Engrosamiento pleural focal derecho. Cardiomegalia. Signos de valvulopatía mitro-aortica. Dilatación de tronco arteria pulmonar que podría traducir hipertensión pulmonar. Ateromatosis cálcica de arterias coronarias y aórtica.